TC de tórax
Hallazgos: Artefacto por movimiento respiratorio. Árbol tráqueo bronquial principal permeable. Secreciones en el lumen de los bronquios segmentarios del lóbulo inferior izquierdo. No se observa imágenes de condensación ni nódulos pulmonares sospechosos. Derrame pleural bilateral moderado a izquierda y leve a derecha asociado a atelectasia completa del lóbulo inferior izquierdo. No se observa neumotórax. Pericardio sin alteraciones. Corazón de tamaño normal. Grandes vasos mediastínicos de calibre y trayecto habituales. Placas calcificadas parietales de vasos supraaórticos, aorta y arterias coronarias. No se observa linfonodos mediastínicos aumentados de tamaño. Catéter venoso yugular derecho con extremo distal en vena cava superior. Imagen hipodensa en el lumen de la vena cava superior, distal al extremo del catéter central. Sonda enteral con loop en el tercio distal del esófago. Masa sólida mamaria izquierda de contornos lobulados, de aproximadamente 38 mm en su eje mayor en el plano axial, con varias lesiones satélite más pequeñas. No se observa adenopatías axilares. No se observa lesiones óseas infiltrativas. Vertebroplastía dorsal media. Secuelas de fracturas costales anteriores derechas.
Impresión diagnóstica: Derrame pleural bilateral moderado a izquierda y leve a derecha. Atelectasia lobar inferior izquierda. Nódulos mamarios izquierdos de aspecto neoplásico. Imagen hipodensa en el lumen de la vena cava superior, que puede corresponder a pequeño trombo o a artefacto por flujo. Ateromatosis aórtica, de vasos supraaórticos y coronaria. Sonda enteral mal posicionada.